Tomografía computada de tórax
Hallazgos: Árbol traqueo bronquial principal permeable. No se observa imágenes de condensación. Pequeño nódulo pulmonar completamente calcificado de 4 mm en la língula (I 120) sin cambios. No han aparecido nuevos nódulos. Superficies pleurales y pericardio, sin alteraciones. Corazón de tamaño normal. Grandes vasos mediastínicos de trayecto y calibre conservados. No se observa adenopatías mediastínicas. Esqueleto torácico sin lesiones óseas traumáticas ni destructivas evidentes. Reservorio de quimioterapia en región pectoral derecha, con extremo distal en aurícula derecha.
Impresión: Examen sin evidencia de diseminación secundaria intratorácica.